TC de tórax

Descripción de hallazgos:
El árbol traqueo bronquial principal se observa permeable. Las estructuras vasculares mediastínicas mantienen configuración habitual. Cámaras cardíacas de tamaño normal. No se observan adenopatías mediastínicas. Pequeños nódulos pulmonares ubicados en los segmentos anterior del lóbulo superior izquierdo y basal antero medial del lóbulo inferior izquierdo, de 3 mm, sin cambios significativos. No se identifica neumotórax ni derrame pleural.

Impresión:
Pequeños nódulos pulmonares izquierdos, sin cambios significativos.